Informe de TC de tórax
Hallazgos: Examen técnicamente adecuado, con buena opacificación de la arteria pulmonar y sus ramas. No se observa defectos de llene en el árbol arterial pulmonar compatibles con trombos de tipo agudo ni crónico. Tronco de la arteria pulmonar de 28 mm de diámetro, resto de grandes vasos mediastínicos sin alteraciones. Ateromatosis calcificada aórtica, vasos supraaorticos y coronarias. Cámaras cardiacas de tamaño aumentado, con relación VD/VI menor 1. No se observa linfonodos mediastínicos aumentados de tamaño. Superficies pleurales y pericardio sin alteraciones. Árbol traqueo-bronquial principal permeable. Pulmones adecuadamente insuflados, sin imágenes de condensación ni nódulos sospechosos. Tenue vidrio esmerilado periférico en el lóbulo inferior derecho. Mínimo enfisema paraseptal apical bilateral. Fracturas en 5°, 6° y 7° arcos costales anteriores izquierdos con signos de consolidación en evolución.
Impresión: Examen sin evidencias de tromboembolismo pulmonar. Cardiomegalia. Ateromatosis calcificada aórtica, vasos supraórticos y coronarias. Leve enfisema pulmonar. Vidrio esmerilado en el lóbulo inferior derecho, inespecífico, pudiera ser de origen inflamatorio